TOMOGRAFÍA COMPUTADA DE TÓRAX

ANTECEDENTES:
Bronquiectasias. Hemoptisis.

HALLAZGOS:
En el territorio vascular pulmonar no se observan defectos de llene que sugieran trombos. El tronco de la arteria pulmonar mide 22 mm. Corazón de tamaño normal. Aorta torácica trayecto y calibre conservado. Arterias bronquiales aumentadas de calibre. Se observa una arteria bronquial derecha y otra izquierda, no se identifican arterias bronquiales ectópicas. En la pared torácica postero inferior izquierda y superficie diafragmática se observan arterias tortuosas y levemente dilatadas que se relacionan con bronquiectasias del LII. Superficies pleurales normales. Tráquea y bronquios permeables. Bronquiectasias bilaterales centrales en el LM, en el lóbulo inferior izquierdo y língula, mayores a izquierda, algunas de ellas quísticas y con contenido mucoso en su interior de baja densidad (20UH). Las arterias bronquiales dilatadas se dirigen especialmente al lóbulo inferior izquierdo. Tenues opacidades nodulares centrolobulillares con atenuación en vidrio esmerilado en el pulmón izquierdo, mayor en las regiones medias. Disminución de densidad del parénquima en el lóbulo inferior izquierdo que sugiere atrapamiento aéreo. Hernia hiatal por deslizamiento con gran parte del estómago en el tórax. Estructura ósea sin lesiones destructivas o infiltrativas.

IMPRESIÓN:
Bronquiectasias bilaterales mayores a izquierda, particularmente en el lóbulo inferior izquierdo. Tenues opacidades nodulares centrolobulillares en el pulmón izquierdo que puede corresponder a un compromiso inflamatorio (bronquiolitis infecciosa) o contenido hemático en la vía aérea distal. Dilatación de arterias bronquiales. Tortuosidad y leve dilatación de arteria diafragmática izquierda y costal inferior izquierda.